DESCRIPCIÓN DE HALLAZGOS:
Traquea y bronquios permeables, de calibre conservado. Condensación en ambos lóbulos inferiores, mayor a izquierda, asociado a disminución de volumen. Engrosamiento bronquial bilateral y dilatación de algunos bronquios, más evidente en el lado derecho. En el lado izquierdo los bronquios más periféricos se observan ocupados. Secreciones bronquiales bilaterales. No se observan masas ni nódulos pulmonares. No se observa derrame pleural. Grandes vasos del mediastino de trayecto y calibre conservado. Ateroesclerosis aórtica y coronaria. Corazón de tamaño normal. Aumento de tamaño de linfonodos mediastínicos e hiliares bilaterales de hasta 12 mm. Linfonodos cervicales inferiores izquierdos levemente aumentados de tamaño. No se observan lesiones óseas.

IMPRESIÓN:
Adenopatías hiliares y mediastínicas, que impresionan en el contexto de su enfermedad. Condensación y atelectasia basal bilateral, que habiéndose descartado una infección pueden estar en el contexto de focos de neumonia en organización y eventualmente una infiltración leucémica.